Tomografía computada de tórax

Descripción de hallazgos:
Árbol tráqueo-bronquial principal permeable. No se observan imágenes de condensación. Nódulo sólido de 5 mm en segmento basal anteromedial de LII. Fenómenos hipoventilatorios en ambas bases. Grandes vasos mediastínicos de trayecto y calibre normal. No se observa calcificaciones en la raíz aórtica. No se observa derrame pleural. Linfonodo mediastínico aislado aumentado de tamaño en ubicación prevascular Corazón de tamaño normal. Hernia hiatal por deslizamiento

Impresión diagnóstica:
No se observa calcificaciones en la raíz aórtica. Nódulo sólido izquierdo, de naturaleza indeterminada. Hernia hiatal por deslizamiento